TOMOGRAFÍA COMPUTADA DE TÓRAX
DESCRIPCIÓN DE HALLAZGOS: Artefacto por movimiento respiratorio, que disminuye la calidad de imagen. Vía aérea principal permeable. No se observa focos de condensación ni nódulos pulmonares de carácter sospechoso. Tenue vidrio esmerilado en el lóbulo medio. Quistes aéreo de pared fina de 6 mm en el segmento apical del lóbulo superior derecho y lateral del lóbulo medio, inespecíficos. No se observa derrame pleural. Pequeñas placas pleurales calcificadas basales posteriores bilaterales. Glándula tiroides atrófica. Grandes vasos mediastínicos permeables. Dilatación del tronco de la arteria pulmonar, mide 33 mm. Placas de ateroma calcificadas y no calcificadas parietales aórticas. Troncos supraaórticos elongados. Corazón de tamaño normal. Calcificaciones en el anillo mitral y los velos de la válvula aórtica, así como en las arterias coronarias, leve cantidad de líquido pericárdico. Pequeñas adenopatías diafragmáticas anteriores derechas de hasta 7 mm y una de 6 mm en la cadena mamaria interna derecha. Sin lesiones óseas de carácter agresivo, acentuados cambios degenerativos en columna vertebral.
IMPRESIÓN: Vidrio esmerilado en el lóbulo medio, inespecífico, pudiera ser de origen inflamatorio. Dilatación de la arteria pulmonar. Pequeñas adenopatías en cadena mamaria interna y diafragmáticas anteriores derechas. Ateromatosis aortocoronaria. Placas pleurales calcificadas bilaterales.